TC DE TÓRAX

HALLAZGOS:
Se logra adecuado contraste a nivel de arteria pulmonar y ramas segmentarias. No se observan defectos de llene sugerentes de trombos. Arteria pulmonar a nivel de la bifurcación de calibre normal, mide 26 mm de diámetro. Cámaras cardiacas de tamaño normal, con relación VD/VI menor a 1. Aumento de grosor de las paredes del ventrículo izquierdo. Aneurisma de aorta descendente con prótesis vascular con una extensión cráneo-caudal de 117 mm y diámetro máximo endoluminal de 33mm, permeable. No se observan signos de extravasación del medio de contraste o cambios inflamatorios perivasculares. Tampoco se identifican hematomas parietales ni flaps de disección. Placas ateromatosas hipodensas, algunas parcialmente calcificadas en aorta ascendente, arco y vasos supraaórticos. No se observan linfoadenopatías mediastínicas. No hay derrame pleural. Pericardio sin alteraciones. Pequeña hernia hiatal por deslizamiento. Árbol tráqueo-bronquial principal permeable. No se observan imágenes de condensación ni nódulos pulmonares mayores de 5mm. Moderado enfisema pulmonar paraseptal y centrolobulillar. Esqueleto torácico sin lesiones de aspecto agresivo.

IMPRESIÓN:
Examen negativo para tromboembolismo pulmonar. Prótesis vascular en aneurisma de aorta descendente, sin evidencia de complicaciones en estudio actual no dirigido. Ateromatosis aórtica y de troncos supraaórticos. Signos de hipertrofia ventricular izquierda. Moderado enfisema pulmonar. Pequeña hernia hiatal por deslizamiento.